Informe de TC de tórax
Descripción de hallazgos: Tráquea y bronquios principales permeables. Dilataciones bronquiales cilíndricas en lóbulo inferior izquierdo y en el segmento medial del lóbulo medio. Grandes vasos mediastínicos de calibre conservado. Ateromatosis cálcica de troncos supraaórticos, aorta y de arterias coronarias. Corazón de tamaño conservado. No se visualiza derrame pericárdico. Múltiples pequeños nódulos en ambos campos pulmonares periféricos de predominio superior, que no superan los 5 mm, a modo ejemplo de los tres mayor tamaño de 4 mm en el segmento superior del lóbulo inferior derecho de 4 mm (imagen 187) y de 3 mm en el segmento basal posterior izquierdo (imagen 263). No see observa nódulos de morfología sospechosa. No visualizo focos de condensación. El lóbulo inferior izquierdo presenta menor calibre de las estructuras vasculares, especialmente los segmentos basales. No hay derrame pleural ni neumotórax No se visualizan adenopatías mediastínicas ni hiliares. Esqueleto torácico sin lesiones de aspecto infiltrativo. Secuelas de fracturas costales posteriores a izquierda.
Impresión: Bronquiectasias en lóbulo medio y lóbulo inferior izquierdo. Ateromatosis cálcica aortocoronaria.